Tomografía computada de tórax
Descripción de hallazgos: Se logra adecuado contraste a nivel de arteria pulmonar y ramas segmentarias. Defecto de llene en rama arterial pulmonar del segmento anterior del LSD sugerente de trombo. Arteria pulmonar a nivel de la bifurcación de calibre normal. Cámaras cardiacas de tamaño normal, sin desviación de septo y con relación VD/VI menor a 1. Árbol tráqueo-bronquial principal permeable. Grandes vasos mediastínicos de trayecto y calibre normal. Atelectasias - condensaciones basales posteriores bilaterales. Derrame pleural bilateral de leve cuantía. No se observa linfonodos mediastínicos aumentados de tamaño. Sonda transesofágica avanzada al abdomen. Catéter venoso central yugular derecho con extremo en vena cava superior. Enfisema de partes blandas en pared torácica izquierda, tercio superior del hemitórax derecho y musculatura paravertebral. Cambios inflamatorios / postquirúrgicos en relación al páncreas. Neumoperitoneo.
Impresión: Hallazgos altamente sugerentes de tromboembolismo pulmonar del segmento anterior del LSD sin signos de sobrecarga ventricular derecha.. Derrame pleural bilateral de leve cuantía. Enfisema en partes blandas de la pared torácica. Neumoperitoneo.